TC de tórax
Hallazgos: Examen técnicamente adecuado, con buena opacificación de la arteria pulmonar y sus ramas. No se observan defectos de llene en el árbol arterial pulmonar compatibles con trombos. Tronco de la arteria pulmonar de 28 mm de diámetro. Cámaras cardiacas de tamaño conservado, con relación VD/VI < 1. Grandes vasos mediastínicos sin alteraciones. No se observan linfonodos mediastínicos aumentados de tamaño. pericardio sin alteraciones. Árbol tráqueo-bronquial principal permeable. Leve engrosamiento bronquial. Pulmones bien insuflados, sin imágenes de condensación . Derrame pleural izquierdo de leve cuantía Nódulos sólidos del lóbulo medio, sin cambios Atelectasia subsegmentaria basal posterior izquierda. Ascenso hemidiafragmático izquierdo. Grandes vasos mediastínicos de trayecto y calibre normal. No se observa derrame pleural. Corazón de tamaño normal. No se observa linfonodos mediastínicos aumentados de tamaño. No se observan lesiones óseas traumáticas ni destructivas. Timo aumentado de tamaño, de hasta 29 mm de grosor, de contornos bien definidos, sin imágenes nodulares sospechosas.
Impresión: Examen sin evidencias de tromboembolismo pulmonar. Pequeños nódulos pulmonares inespecíficos. Sin cambios Mínimo derrame pleural izquierdo Hiperplasia tímica. Sin variaciones.